Informe de TC de tórax
Hallazgos: Árbol traqueo-bronquial principal permeable. Persisten sin cambios significativos múltiples nódulos pulmonares bilaterales, el mayor de 6 mm en el lóbulo medio. Bandas densas parenquimatosas en el lóbulo inferior derecho asociadas a algunas bronquiectasias y bronquiolectasias, sin cambios significativos. Se han hecho más evidentes algunas opacidades reticulares y en vidrio esmerilado periféricas bilaterales, mayores en los lóbulos inferiores. No se observa derrame pleural ni pericárdico. Corazón de tamaño normal. Grandes vasos de trayecto y calibre normales. Calcificaciones parietales a nivel del cayado aórtico. Linfonodos mediastínicos e hiliares de tamaño conservado. Marcada espondilosis de la columna dorsal.
Impresión: Nódulos pulmonares bilaterales estables en tamaño. Opacidades reticulares y en vidrio esmerilado pulmonares bilaterales según lo descrito, que pueden traducir enfermedad pulmonar intersticial inicial. Ateromatosis aórtica.